Informe de TC de tórax
Descripción de hallazgos: Se obtiene contraste adecuado de la arteria pulmonar y sus ramas hasta nivel segmentario. El tronco de la arteria pulmonar se observa de calibre normal. No se identifica defecto de llene sugerente de trombo. Cámaras de tamaño normal. Relación ventrículo izquierdo - ventrículo derecho menor a 1. Discreto aumento de grosor del pericardio. El árbol traqueo bronquial principal se observa permeable. En ambos pulmones se observa imágenes de enfisema centro lobulillar distribuido fundamentalmente en los lóbulos superiores. En el segmento lateral del lóbulo medio se identifica un nódulo de 6 mm de diámetro. Aorta y sus ramas de calibre normal. No se observa linfonodos mediastínicos aumentados de tamaño.
Impresión: Examen negativo para tromboembolismo pulmonar. Enfisema pulmonar. Nódulo pulmonar pequeño de naturaleza indeterminada. Discreto aumento de grosor del pericardio de carácter inespecífico.